Informe de TC de tórax
Descripción de hallazgos: Examen técnicamente adecuado, con buena opacificación de la arteria pulmonar y sus ramas. No se observan defectos de llene en el árbol arterial pulmonar compatibles con trombos. Tronco de la arteria pulmonar de 31 mm de diámetro, con tortuosidad de sus ramas principales. Ausencia de contraste en la vena hemiácigos. Aumento de diámetro de las bronquiales. Cámaras cardiacas de tamaño aumentado, con relación VD/VI < 1. Calcificaciones en arterias coronarias. Pericardio sin alteraciones. Aorta de calibre conservado con extensa ateromatosis mixta comprometiendo el arco aórtico, ramas supra-aorticas, aorta descendente y abdominal, con múltiples ulceraciones a nivel abdominal. Adenopatías mediastínicas algunas de ellas calcificadas. Derrame pleural bilateral mayor a derecha. Árbol traqueo-bronquial principal permeable, con engrosamiento de la pared bronquial Engrosamiento reticular subpleural, asociado a panal de predominio bibasal y áreas de vidrio parcheadas en ambos lóbulos superiores, lóbulo medio y língula. No se observan nódulos sospechosos Esqueleto torácico sin lesiones traumáticas ni infiltrativas evidentes. Cambios degenerativos de articulaciones glenohumerales Bocio Quistes renales bilaterales
Impresión: Examen sin evidencias de tromboembolismo pulmonar. Enfermedad pulmonar intersticial con patrón UIP, asociado a signos de hipertensión pulmonar. Áreas de vidrio esmerilado en ambos lóbulos superiores, lóbulo medio y língula que podría estar en contexto de cuadro inflamatorio - infeccioso. Derrame pleural bilateral mayor a derecha. Cardiomegalia. Ateromatosis coronaria. Ateromatosis aórtica Bocio Quistes renales bilaterales.